DESCRIPCIÓN DE HALLAZGOS: Defecto de llene para el segmento posterior del lóbulo inferior izquierdo. El tronco de la arteria pulmonar principal mide 33 mm. Corazón difusamente aumentado de tamaño. La relación ventrículo derecho-ventrículo izquierdo = 1. Dilatación de ambas venas cavas. Reflujo en la vena cava inferior y a las venas hepáticas. La aorta ascendente mide 50 mm y la descendente 33 mm. Pericardio normal. Tráquea y bronquios permeables. Engrosamiento bronquial bilateral. Moderado derrame pleural bilateral. Condensación en ambos lóbulos inferiores asociado al derrame. Condensación en la língula y apicoposterior en contacto con la cisura mayor. Placas de ateroma calcificadas en aorta y arterias conarias.
IMPRESIÓN DIAGNÓSTICA: Hallazgos compatible con tromboembolismo pulmonar segmentario izquierdo. Cardiomegalia. Signos de sobrecarga ventricular derecha. Signos de edema pulmonar intersticial. Moderado derrame pleural bilateral. Condensación pulmonar en lóbulos inferiores asociada al derrame. Condensación en el lóbulo superior izquierdo. Ateromatosis aórtica y de arterias coronarias.